Tomografía computada de tórax
Hallazgos: Examen técnicamente adecuado, con buena opacificación de la arteria pulmonar y sus ramas. No se observan defectos de llene en el árbol arterial pulmonar compatibles con trombos. Tronco de la arteria pulmonar de 25 mm de diámetro. Cámaras cardiacas de tamaño conservado, con relación VD/VI < 1. Grandes vasos mediastínicos de calibre y trayecto normales. No se observan linfonodos mediastínicos aumentados de tamaño. Pericardio sin alteraciones. Leve derrame pleural izquierdo. Árbol traqueo-bronquial principal permeable. Pulmones adecuadamente insuflados, sin imágenes de condensación ni nódulos mayores de 4 mm. Esqueleto torácico sin lesiones de aspecto agresivo. Aumento de densidad y volumen de las partes blandas de la pared torácica izquierda. Asocia la presencia de algunos linfonodos axilares izquierdos de morfología redondeada. Sonda enteral con extremo distal infradiafragmático.
Impresión diagnóstica: Examen sin evidencias de tromboembolismo pulmonar. Leve derrame pleural izquierdo. Aumento de densidad y volumen de las partes blandas de la pared torácica izquierda.